Tomografía computada de tórax
Descripción de hallazgos: Árbol traqueo-bronquial principal permeable. Pulmones sin imágenes de condensación. Persisten el engrosamiento septal liso bilateral y algunos escasos tenues nódulos centrolobulillares de predominio en ambos lóbulos superiores. Opacidad nodular de 5 mm en el segmento superior del lóbulo inferior izquierdo, de menor tamaño (previamente 7 mm). Ha aparecido una opacidad nodular en vidrio esmerilado peribroncovascular en el segmento apicoposterior del lóbulo superior izquierdo, no evidente en estudio previo. Atelectasias subsegmentarias bibasales. Mínimo enfisema centrolobulillar. Superficies pleurales y pericardio sin alteraciones. Corazón de tamaño normal. Leve dilatación del tronco la arteria pulmonar de hasta 22 mm, sin cambios. Resto de los grandes vasos mediastínicos de trayecto y calibre normales. Extensa ateromatosis aortocoronaria y de troncos supraaórticos. No han aparecido linfonodos mediastínicos aumentados de tamaño. Esqueleto torácico sin lesiones destructivas ni infiltrativas evidentes.
Impresión diagnóstica: Los hallazgos pulmonares descritos pueden estar en contexto de un cuadro inflamatorio-infeccioso. Se sugiere controlar, dado el antecedente clínico. Leve dilatación del tronco de arteria pulmonar, sin cambios. Ateromatosis aortocoronaria troncos supraaórticos.